TC de tórax

Hallazgos:
Se obtuvo representación adecuada del territorio arterial pulmonar con inyección de contraste endovenoso, demostrando que el tronco de la arteria pulmonar es de calibre normal (2,3 cm) y que se encuentra permeable al igual que las ramas intra pulmonares, no hay defectos de llene ni ramas ocluidas. La vena cava superior, ambas venas subclavias y yugulares internas se ven permeables. Hay un reservorio de quimioterapia en la pared torácica superior derecha que tiene su extremo distal de catéter en la vena cava superior. Engrosamiento masivo del plano correspondiente a la pleural derecha, alcanzando espesores de hasta 10 cm, rodeando completamente el pulmón derecho, desplaza el mediastino, tiene realce heterogéneo con la administración de contraste y en su espesor se reconoce restos de material de Pleurodesis. Determina compresión significativa del ventrículo derecho, especialmente su tracto de entrada superior, y pared libre. Vena cava inferior permeable, levemente desplazada y estenótica por la masa recién descrita. Tráquea y bronquios principales permeables, desplazamiento y leve estenosis del bronquio fuente derecho y segmentarios basales a derecha por la masa recién descrita. El esófago torácico aparece desplazado por esta masa. En los cortes abdominales se ve glándulas supra renales normales, dilatación de la vía biliar extra hepática. Engrosamiento del plano muscular de la pared costal derecha, por invasión por masa pleural descrita. Aorta torácica de calibre normal, permeable, sin alteraciones parietales.

Impresión diagnóstica:
Gran masa pleural derecha, que determina compresión del ventrículo derecho. No hay evidencias de tromboembolismo ni trombosis de vena cava superior. Signos de invasión de la pared torácica derecha.